Hallazgos: Tráquea y bronquios de calibre normal, permeables. Secreciones traqueales. Leve enfisema paraseptal. No se identifica áreas de condensación ni lesiones nodulares pulmonares de carácter sospechoso. No se observa derrame pleural. Corazón de tamaño normal. Stent en arteria circunfleja. Calcificaciones coronarias. Arteria pulmonar de calibre normal. Aorta de calibre normal, con ateromatosis mixta en el cayado leve. Ateromatosis no obstructiva en troncos supraaórticos. No se identifica adenopatías en mediastino. No se observa lesiones óseas. Aumento de tamaño del lóbulo tiroideo derecho .
Impresión: Leve enfisema pulmonar. Ateromatosis aortocoronaria. Bocio leve.